TC de tórax
Antecedentes clínicos: Cáncer testicular no seminoma. Se compara con examen de enero de 2018.
Hallazgos: Vía aérea principal permeable. No se observa focos de condensación. Persiste nódulo sólido de 4 mm en el segmento basal lateral del lóbulo inferior izquierdo (imagen 233), sin cambios. Nódulo poligonal subpleural del segmento basal posterior del lóbulo inferior derecho, de 6 mm, con aspecto de linfonodo intrapulmonar o también sin cambios. No han aparecido otros nódulos. No se observa derrame pleural. Grandes vasos mediastínicos permeables y de calibre normal. Corazón de tamaño normal. No se observa derrame pericárdico. No se observa adenopatías mediastínicas, hiliares ni axilares. No se identifica lesiones óseas destructivas.
Impresión: Pequeños nódulos pulmonares, de naturaleza indeterminada, estables en tamaño.